Tomografía computada de tórax
Descripción de hallazgos: Tráquea y bronquios principales permeables. Pequeñas imágenes impactación mucosa bronquiolar. Pulmones bien insuflados, sin imágenes de condensación. Cisura accesoria para el segmento basal medial del lóbulo inferior derecho. Superficies pleurales sin alteraciones. Corazón de tamaño normal. Mínima cantidad de líquido pericárdico hacía anterior. Grandes vasos mediastínicos de trayecto y calibre normal. No se observan lesiones óseas traumáticas ni destructivas.
Impresión: Examen sin hallazgos de significado patológico.